INFORME DE TC DE TÓRAX

HALLAZGOS:
Vía aérea principal permeable. Algunas imágenes de enfisema del centrolobulillar de predominio apical bilateral. Densidades lineales de aspecto cicatricial apical bilateral mayor a derecha. Algunas áreas de atenuación en vidrio esmerilado centrolobulillar y otras de predominio periférico parcheado y subpleural mayor en la base derecha. Nódulo completamente calcificado de 4 mm de bordes regulares en el segmento basal posterior del lóbulo inferior izquierdo. No se observa derrame pleural. Grandes vasos mediastínicos de trayecto y calibre normal. Arco aórtico con placas de ateroma calcificadas. Se observan linfonodos levemente aumentados de tamaño en la ventana aortopulmonar de hasta 13 mm de diámetro. Corazón de tamaño normal. Calcificaciones en arterias coronarias.

IMPRESIÓN:
Enfisema pulmonar. Los hallazgos descritos son compatibles con enfermedad pulmonar intersticial y bronquiolar asociada al tabaco. Cambios cicatriciales apicales. Ateromatosis cálcica aórtica y coronaria.